DESCRIPCIÓN DE HALLAZGOS: Árbol traqueo- bronquial principal permeable. Tubo traqueal a 23 mm de la carina. No se observan focos de condensación ni nódulos sospechosos. Atelectasias subsegmentarias en los lóbulos inferiores. No se observa derrame pleural ni pericárdico significativos. Corazón de tamaño normal. Grandes vasos mediastínicos de calibre y trayecto normales. Catéter venoso derecho con extremo distal en vena cava superior. No se observa linfonodos mediastínicos aumentados de tamaño. Esqueleto torácico sin lesiones traumáticas ni destructivas.
IMPRESIÓN: Atelectasias subsegmentarias en lóbulos inferiores.